Informe de TC de tórax

Descripción de hallazgos:
Arbol tráqueo bronquial principal permeable. Imágenes de leve retículo intralobulillar bibasal de predominio basal y periférico. No se observa panal, imágenes de condensación ni nódulos mayores a 4 mm. En leve enfisema pulmonar. Quistes enfisematosos de 9 mm. en el LID. Superficies pleurales y pericárdicas sin alteración. Corazón de tamaño normal. Grandes vasos mediastínicos de trayecto y calibre normales. No se observa linfonodos aumentados de tamaño. Signos de espondilosis dorsal.

Impresión diagnóstica:
Leve enfisema pulmonar. Tenue patrón reticular posterior que puede estar en el contexto de una enfermedad intersticial inicial.